Informe de TC de tórax

Hallazgos:
Extensa masa sólida que compromete gran parte del mediastino medio y anterior derecho, parcialmente delimitable, con realce heterogéneo, con extensas áreas de menor densidad compatibles con necrosis, que mide aproximadamente 11 x 10 x 9,6 cm. Determina compromiso de vena cava superior, arteria para el lóbulo superior y vena pulmonar superior a derecha. Además, produce desplazamiento de las estructuras de la línea media y ejerce compresión de aurícula derecha, arteria interlobar derecha y bronquios para el lóbulo superior derecho y lóbulo medio. Otros nódulos y masas sólidas de similares características, con áreas de necrosis paracardíacas derechas, la mayor mide aproximadamente 35 x 30 mm, en contacto con la vena cava inferior. Tráquea y bronquios principales izquierdos permeables. Pequeño foco de condensación en el segmento basal posterior del lóbulo inferior derecho Nódulo pulmonar sólido de 20 mm en el segmento apical del lóbulo superior derecho con halo en vidrio esmerilado y otros nódulos sólidos lobulados más pequeños en el mismo segmento. Algunos nódulos pulmonares derechos menores de 4 mm. Opacidad en vidrio esmerilado en el segmento medial del lóbulo medio, inespecífica. No se observa derrame pleural ni neumotórax. Aorta torácica de calibre conservado. Defecto de llene hipodenso compatible con trombo que se extiende desde la vena yugular izquierda por el tronco venoso braquiocefálico hacia la primera porción de vena cava superior. Circulación colateral venosa en el hemitórax izquierdo. Tronco de la arteria pulmonar de calibre normal. Defecto de llene central y dilatación de ramas arterias pulmonares segmentarias y subsegmentarias basales posteriores de los lóbulos inferiores compatibles con trombos. Corazón de tamaño conservado. No se observa derrame pericárdico. Linfonodos axilares derecho, supraclaviculares bilaterales, mediastínicos e hiliares derechos aumentados de tamaño.

Impresión:
Extensa masa mediastínica derecha de aspecto neoplásico, compatible con diagnóstico de referencia, con compromiso de estructuras broncovasculares según lo descrito. Adenopatías axilares derechas, supraclaviculares y mediastínicas bilaterales e hiliar derechas. Foco de condensación basal derecho. Nódulos pulmonares derechos de naturaleza indeterminada. Tromboembolismo pulmonar bilateral segmentario y subsegmentario sin signos de sobrecarga ventricular. Trombosis venosa yugular y de tronco braquiocefálico a izquierda y de vena cava superior.